Hallazgos:
Árbol traqueo-bronquial principal permeable. No se observa focos de condensación ni nódulos mayores de 4 mm. Patrón reticular con engrosamiento septal inter e intralobulillar bilateral, periférico y peribroncovascular, de mayor magnitud en el LSD, asociado a bronquiolectasias por tracción y escaso vidrio esmerilado, sin panal ni distribución ápico-basal, de similar magnitud que estudio anterior. Corazón de tamaño normal. Pericardio sin alteraciones. Grandes vasos mediastínicos de trayecto y calibre normales. No se observan defectos de llene en los troncos de ambas arterias pulmonares, en este estudio no angiográfico. Adenopatías mediastínicas e hiliares bilaterales, de hasta 12 mm de diámetro menor, de similar tamaño que estudio previo. Esqueleto torácico sin lesiones traumáticas ni infiltrativas evidentes Reservorio subcutáneo pectoral derecho con catéter con extremo distal en vena cava superior.

Impresión:
Enfermedad intersticial difusa con patrón inconsistente con UIP, de similar compromiso que estudio previo. Adenopatías mediastínicas e hiliares bilaterales, de similar tamaño.